Tomografía computada de tórax
Hallazgos: Árbol traqueo bronquial principal permeable. Bronquiectasias quísticas en el lóbulo superior derecho. Cambios cicatriciales en el lóbulo superior derecho y en menor proporción en el lóbulo medio. Se ha hecho evidente engrosamiento de los septos interlobulillares y del intersticio axial en forma bilateral, de predominio hacia lóbulos superiores. Opacidad focal en vidrio esmerilado en el segmento basal posterior del lóbulo inferior derecho de 10 mm de diámetro (imagen 165). Existen otras dos opacidades en el segmento lateral del lóbulo inferior izquierdo, menor definidas que la anterior. Micronódulos centrolobulillares en el pulmón derecho, especialmente en el segmento superior del lóbulo inferior, presentes en examen previo, sin cambios significativos. Esto se acompaña de tenue vidrio esmerilado difuso bilateral. Nódulo calcificado en el segmento anterior del lóbulo superior derecho (imagen 112), benigno. No se observan focos de condensación. Superficies pleurales y pericárdica sin alteraciones. Corazón de tamaño normal. Grandes vasos mediastínicos de calibre y trayecto conservado. Reservorio de quimioterapia en la pared torácica anterior derecha, con catéter venoso central, con su extremo distal en vena cava superior. No se observa linfonodos mediastínicos mayores de 10 mm de diámetro menor. No se observa adenopatías axilares. Difuso aumento de la densidad ósea del esqueleto torácico. Prótesis mamaria izquierda. Colelitiasis. Hígado de estructura algo heterogénea, con pequeñas lesiones focales hipodensas, descrito en Colangioresonancia reciente. Leve cantidad de líquido libre peritoneal perihepático.
Impresión: Cambios cicatriciales del lóbulo superior derecho. Micronódulos centrolobulillares pulmonares derechos, compatible con compromiso inflamatorio de la vía aérea pequeña. Engrosamiento intersticial bilateral, que plantea los diagnósticos diferenciales de edema versus linfangitis carcinomatosa. Aumento difuso de la densidad ósea del esqueleto torácico de aspecto secundario. Ascitis leve.